TC de tórax
Descripción de hallazgos: Arbol traqueobronquial principal permeable. Se identifica foco de condensación. Nódulos pulmonares sin cambios de tamaño ni morfología en relación a examen previo. Pequeños focos fibróticos peribroncovasculares en lóbulo medio y segmento basal medial sin cambios con respecto a examen previo. Ha aparecido un foco de atenuación en vidrio esmerilado en segmentos basales del lóbulo inferior izquierdo. Corazón de tamaño conservado. Aorta torácica permeable y de calibre normal con placas de ateroma parietales calcificadas al igual que arterias coronarias. Tronco de la arteria pulmonar mide 32 mm. Drenaje venoso pulmonar anómalo en vena de segmento anterior del lóbulo superior derecho a vena cava superior. No se observa linfonodos mediastínicos aumentados de tamaño. Linfonodos hiliares izquierdos aumentados de tamaño. Pequeña hernia hiatal por deslizamiento.
Impresión: Nódulos pulmonares bilaterales de naturaleza indeterminada sin cambios con respecto al examen previo. Aparición de opacidad de foco en vidrio esmerilado en lóbulo inferior izquierdo que puede corresponder a proceso inflamatorio-infeccioso. Leve aumento del calibre de la arteria pulmonar que puede traducir hipertensión pulmonar. Drenaje venoso pulmonar anómalo derecho. Ateromatosis cálcica aórtica y arterias coronarias.